TC de tórax
Descripción de hallazgos: Árbol tráqueo-bronquial principal permeable. El ensanchamiento del mediastino es secundario a estructuras vasculares, aumento de tejido adiposo y leve rotación de estructuras mediastínicas, no patológico. Pulmones bien insuflados, sin imágenes de condensación. No se observan nódulos mayores de 3 mm. No se observa derrame pleural. Grandes vasos mediastínicos de trayecto y calibre normal. Corazón de tamaño normal. No se observan linfonodos mediastínicos aumentados de tamaño. Nódulo hipodenso tiroídeo derecho de 9 mm. Litiasis renal izquierda de 8 mm. Colelitiasis.
Impresión: Ensanchamiento mediastínico no patológico. Nódulo tiroideo.